Tomografía computada de tórax
Descripción de hallazgos: Árbol traqueo-bronquial principal permeable. Traqueotomía bien posicionada. Secreciones en el bronquio fuente izquierdo. Persiste foco condensación y atelectasia del lóbulo inferior izquierdo, de menor extensión. Regresión significativa de los focos de condensación del segmento lateral del lóbulo medio y lingular. Se ha hecho evidente un nódulo sólido de 13 mm ubicado en la língula (imagen 222), no comparable, debido a que previamente ese segmento no se encontraba expandido. Resolución casi completa del derrame pleural izquierdo, con tubo de drenaje pleural en la base. Persiste el derrame pleural derecho, con realce de las hojas pleurales, loculado en el lóbulo inferior, sin cambios significativos. Se ha retirado tubo de drenaje pleural basal derecho. Enfisema pulmonar leve sin cambios. Adenopatías mediastínicas, sin cambios. Recambio con prótesis de la aorta ascendente y extensa disección residual que compromete todo el arco y la aorta, con falso lumen ampliamente permeable sin cambios. Persiste también el aneurisma con escasa trombosis marginal del ductus, sin variación. Catéteres venosos subclavio y yugular derecho con su extremo distal en vena cava superior. Resto del examen sin cambios significativos.
Impresión: Disminución en extensión de los focos de condensación del lóbulo inferior izquierdo, lóbulo medio y língula. Resolución del derrame pleural izquierdo. Derrame pleural derecho loculado, sin cambios significativos. Nódulo pulmonar lingular, de naturaleza indeterminada.